Tomografía computada de tórax
Descripción de hallazgos: Tráquea y bronquios fuente permeables. Estenosis severa del bronquio para el lóbulo superior derecho, con lúmen irregular, sugerente de infiltración, en el contexto de un gran conglomerado de adenopatías mediastínicas que ocupan la región para traqueal derecha superior e inferior, el hilio pulmonar derecho, que mide por lo menos 6 cm de diámetro, con áreas hipodensas tras la administración de contraste y probablemente corresponden a necrosis. También hay adenopatías pre vasculares, de hasta 3,4 cm. Las adenopatías descritas determinan estenosis de la vena cava superior, la que sin embargo se demuestra permeable con la administración de contraste. Nódulo pulmonar de 2,2 cm , y otros dos nódulos más pequeños en el límite entre el segmento anterior y posterior del lóbulo superior derecho. No observo otros nódulos ni masas pulmonares. No observo derrame pleural. Corazón de tamaño normal. Aorta y arteria pulmonar, permeables a nivel del tronco, estenosis de la rama derecha en el contexto de la adenopatías ya descritas. No hay alteraciones tomográficas del esófago torácico.
Impresión: Gran conglomerado de adenopatías mediastínicas e hiliar derecha, asociadas a un nódulo pulmonar del lóbulo superior derecho. Plantea la posibilidad de una lesión broncogénica neoplásica conectada en su compromiso ganglionar secundario.